Informe de TC de tórax

Descripción de hallazgos:
Examen tomado en decúbito prono. Árbol traqueo-bronquial principal permeable. Tubo endotraqueal bien situado. Persiste patrón micronodular de distribución al azar (miliar), difícil de comparar con estudio previo por sobre posición de focos de consolidación y áreas de vidrio esmerilado. En las áreas comparables, impresiona de similar cuantía. Extensos focos de condensación a nivel del segmento anterior y lingular del LSI, además de segmento anterior del LSD y lóbulo medio. Uno de los focos de condensación lobulillares, localizado en el segmento basal anterior del LID, presenta cavitación de 9 mm. Se observa engrosamiento septal de predominio en los ápices, opacidades centrilobulillares y leve derrame pleural bilateral, que impresionan corresponder a congestión vascular pulmonar. Grandes vasos mediastínicos de trayecto calibre conservados. Catéter venoso central yugular derecho con su extremo en aurícula derecha. Corazón de tamaño normal. No se observa derrame pericárdico. Adenopatías paratraqueales, paraaórticas, subcarinales e hiliares sin cambios significativos respecto a examen previo. Estructura ósea sin hallazgos patológicos significativos. Sonda enteral avanzada hasta el estómago. Hepatomegalia. Ascitis.

Impresión diagnóstica:
Control de TBC miliar, con patrón micronodular sin cambios significativos respecto a examen previo en áreas comparables. Extensas condensaciones en porciones anteriores de ambos pulmones. Signos de congestión vascular pulmonar. Hepatomegalia. Ascitis.